TC de tórax
Hallazgos: Árbol traqueo-bronquial principal permeable. No se identifica imágenes de condensación ni nódulos sospechosos. Pequeño linfonodo cisural izquierdo de 5 mm, de aspecto benigno, sin cambios (imagen 126). Pequeños nódulos menores de 3 mm en los lóbulos superiores, también sin cambios. Superficies pleurales y pericardio sin alteraciones. Corazón de tamaño normal. Grandes vasos mediastínicos de calibre y trayecto normales. Ateromatosis parcialmente calcificada del arco aórtico. No se identifica linfonodos mediastínicos aumentados de tamaño. Han aparecido algunas áreas de esclerosis en los cuerpos vertebrales desde T5 a T10, T12 y en los segmentos visibles de la columna lumbar. Leve anterolistesis en cuerpos vertebrales dorsales superiores y fusión de apófisis espinosas. Cambios postquirúrgicos en la mama derecha. Pequeña hernia hiatal por deslizamiento.
Impresión: Áreas de esclerosis de los cuerpos vertebrales descritos que podría corresponder a compromiso metastásico de primario conocido. Ateromatosis aórtica. Pequeña hernia hiatal.